Informe de TC de tórax
Hallazgos: Árbol traqueo bronquial principal permeable. Persiste opacidad nodular en el segmento basal, anterior del LID (imagen 95), sin cambios respecto a estudio previo. No han aparecido otros nódulos. Superficies pleurales y pericardio sin alteraciones. Corazón de tamaño normal. Grandes vasos mediastínicos de calibre y trayecto habituales. No se observan linfonodos hiliares ni mediastínicos mayores a 10 mm. Catéter venoso en vena cava superior. Esqueleto torácico sin lesiones destructivas.
Impresión: Pequeño nódulo pulmonar de naturaleza indeterminada, sin cambios respecto a examen previo.